Tomografía computada de tórax

Hallazgos:
Arteria pulmonar de calibre conservado. En la rama para el segmento medial del lóbulo inferior derecho se observa una fina imagen lineal que sugiere un trombo crónico. No se observan otras alteraciones en el árbol arterial pulmonar. Aorta y Cava de calibre y trayecto normales. Ateromatosis aórtica aisladas. Vasos supraaórticos de trayecto y calibre conservados. Arteria vertebral izquierda que nace del cayado aórtico como variante. Corazón de tamaño y configuración normal, sin signos de sobrecarga derecha, con relación VD/VI menor de 1. No se observa engrosamiento pericárdico ni derrame. Esófago normosituado, sin dilatación patológica. No se observan adenopatías mediastínicas ni hiliares. Traquea y bronquios fuentes permeables, de trayecto conservado. Parénquima pulmonar sin imágenes patológicas. No se observa neumotórax ni derrame pleural: Cifosis importante, asociado a escasos signos degenerativos de la columna dorsal. Ascenso diafragmático derecho sin alteraciones visibles en el tórax o intra-abdominal.

Impresión:
AngioTC de Tórax sin evidencias de TEP agudo. Ateromatosis aórtica cálcica. Cifosis. Ascenso diafragmático derecho.